Informe de TC de tórax
Descripción de hallazgos: Tráquea y bronquios principales permeables. Respecto al examen previo han aparecido múltiples focos de consolidación peribronquiales en ambos campos pulmonares tanto en lóbulos superiores como inferiores y abundante opacidades centro lobulillares ramificadas y en árbol en brote. Se asocian a algunas imágenes de impactación mucosa bronquial de nivel subsegmentario en los inferiores. No hay lesiones cavitadas. En el mediastino se ve linfonodos de hasta 10 mm. de diámetro menor, pero con hilio adiposo conservado en la región paratraqueal inferior. Corazón de tamaño normal. No hay derrame pleural ni pericárdico. Aorta torácica y arteria pulmonar de calibre conservado. Vía venosa subclavia izquierda con extremo distal en vena cava superior.
Impresión: Compromiso pulmonar descrito planteada como primera posibilidad una etiología infecciosa (bronconeumonía).